HALLAZGOS: Árbol tráqueo bronquial principal permeables, con algunas áreas de contenido denso, de aspecto nodular, que se moviliza en las adquisiciones post tos, compatible con secresiones. Engrosamiento de las paredes bronquiales de distribución multilobar, sin cambios significativos con respecto a examen previo. Enfisema centrolobulillar, de predominio en los lóbulos inferiores, de similar extensión con respecto a examen previo. Han disminuido signos de bronquiolitis. No se observan imágenes de condensación, derrame pleural ni neumotórax. Nódulo calcificado de 4 mm en el segmento posterior del lóbulo superior izquierdo, sin cambios. Los nódulos descritos en los segmentos basal posterior y posterior del lóbulo superior derecho, permanecen estables en su tamaño, de 6 y 3 mm respectivamente. No se observan nuevos nodulos pulmonares. Linfonodos mediastínicos calcificados, principalmente a nivel hiliar y paratraqueal inferior. Material denso quirúrgico en relación al mediastino anterior. No se visualiza masas. Grandes vasos mediastínicos de calibre normal. La aorta ascendente mide 38 mm y el tronco de la arteria pulmonar mide 25 mm. Algunas placas de ateromas calcificadas del arco aórtico. Corazón de tamaño normal. No se observa derrame pericárdico. Esqueleto óseo torácico sin lesiones significativas.
IMPRESIÓN: Control de timoma operado. Nódulos pulmonares sólidos, sin cambios con respecto al examen previo. Resolución de signos de bronquiolitis. Leve enfisema, sin signos de progresión. Linfonodos hiliares y mediastínicos calcificados. Ateromatosis aórtica.